TOMOGRAFÍA COMPUTADA DE TÓRAX

ANTECEDENTES CLÍNICOS:
El estudio preoperatorio. IAM.

HALLAZGOS:
Aorta torácica de calibre normal en todos sus segmentos, con diámetro máximo de 39 mm en porción ascendente. Presenta mínima calcificación parietal en su segmento ascendente y leve en región sinusal, arco y aorta descendente. Troncos supraaórticos de configuración habitual, con pequeñas placas calcificadas en sus orígenes. Corazón de tamaño normal. Calcificaciones en el plano del anillo aórtico y en vasos coronarios. Pericardio fino, sin derrame. Distancia mínima del borde posterior del esternón a la para el VD de 23 mm. Leve derrame pleural bilateral, mayor a derecha, con opacidades y bandas atelectásicas bilaterales, mayores en ambas bases pulmonares. Engrosamiento septal liso en ambos lóbulos inferiores, de aspecto congestivo. Vía aérea principal permeable. Secreciones traqueales en bronquio fuente derecho. Engrosamiento bronquial bilateral, con algunas imágenes de impactación mucosa de la vía aérea distal. No se observan imágenes de condensación. Pequeña opacidad nodular parcialmente calcificada en el segmento apical del lóbulo superior derecho (imagen 23). Opacidad en vidrio esmerilado en el segmento anterior del lóbulo superior derecho de 18 mm, adyacente a cambios al contorno de una articulación condrocostal. No se observan otros nódulos pulmonares mayores de 5 mm de diámetro. Trazas de enfisema centrolobulillar bilateral y mínimo enfisema paraseptal Tronco de la arteria pulmonar de 29 mm de diámetro. No se observan linfonodos mediastínicos mayores de 10 mm. No identifico lesiones óseas agresivas evidentes. Esplenomegalia de hasta 15 mm y porciones visibles del hígado de contornos lobulados y con aumento del espacio en sus cisuras, hallazgos que pueden estar en contexto de daño hepático crónico.

IMPRESIÓN:
Foco de opacidad de vidrio esmerilado en el lóbulo superior derecho. Si bien puede estar en relación a los cambios osteodegenerativos adyacentes o de origen inflamatorio infeccioso, se sugiere controlar. Leve enfisema pulmonar. Derrame pleural bilateral. Ateromatosis aórtica-coronaria y de troncos supraaórticos. Signos de daño hepático crónico.